Informe de TC de tórax

Hallazgos:
Deformidad postraumática de la parrilla costal izquierda lo que determina menor volumen del pulmón izquierdo. Numerosas densidades centrolobulillares con configuración en árbol en brote en lóbulo inferior y língula, asociadas a aumento de grosor de la pared bronquiales, focos de condensación lobulillar e impactación mucosa de bronquios segmentarios y subsegmentarios. Bronquiectasias cilíndricas en língula. En el LSI se observa también algunas áreas de atenuación en vidrio esmerilado así como en el segmento basal medial del LID. Zona hiperlúcida y con escasos elementos vasculares en el LII, compatible con signos indirectos de bronquiolitis constrictiva. Linfonodos mediastínicos discretamente aumentados de tamaño posiblemente reactivos. Corazón de tamaño normal, discretamente desviado hacia la izquierda . Tronco de la arteria pulmonar dilatado. Calcificaciones parietales aórticas.

Impresión:
Patología la vía aérea caracterizada por bronquiectasias y signos de bronquiolitis infecciosa. Signos de bronquiolitis constrictiva en el LII. Dilatación del tronco de la arteria pulmonar que puede traducir hipertensión pulmonar. Deformidad postraumática de la parrilla costal izquierda.